HALLAZGOS: Árbol traqueobronquial principal permeable. Leve engrosamiento bronquial difuso. Tapones mucosos periféricos. Se observa un foco de vidrio esmerilado, parcheado y único, de distribución peribroncovascular en la língula. No se identifica imágenes de condensación ni nódulos sospechosos. Nódulo subsólido de 2 mm en segmento anterior del LSI (imagen 179). Nódulo calcificado de 4 mm en el segmento basal lateral del LII, benigno (imagen 238). Superficies pleurales y pericardio sin alteraciones. Corazón de tamaño normal. Grandes vasos mediastínicos de trayecto y calibre conservado. No se observan linfonodos mediastínicos aumentados de tamaño. Esqueleto torácico sin lesiones de aspecto agresivo.
IMPRESIÓN DIAGNÓSTICA: Pequeño foco de vidrio esmerilado único lingular, hallazgo indeterminado para neumonía COVID-19. Considerar éste y otros diagnósticos diferenciales.